HALLAZGOS: Árbol tráqueo-bronquial principal permeable. No observo focos de consolidación. Nódulo sólido en el segmento anterior del lóbulo superior derecho de 4 mm (imagen 129) y nódulo del segmento ápico-posterior del lóbulo superior izquierdo de 3 mm (imagen 122), sin cambios. No se observan nuevos nódulos pulmonares. No observo derrame pleural. Corazón de tamaño normal. Pericardio sin alteraciones. Grandes vasos mediastínicos de calibre y trayecto normal. No observo linfonodos mediastínicos aumentados de tamaño. Esqueleto torácico sin lesiones traumáticas ni infiltrativas evidentes. Reservorio de quimioterapia proyectado en región pectoral derecha, con extremo distal en la vena cava superior, sin cambios. Herniación discal en la plataforma superior de T11, sin variaciones.
IMPRESIÓN: Nódulos pulmonares bilaterales de naturaleza indeterminada, estables.